Descripción de hallazgos: Tubo traqueal bien posicionado. Arbol tráqueo bronquial principal permeable, de calibre normal. Compromiso pulmonar difuso caracterizado por aumento de la densidad en “vidrio esmerilado” con respeto relativo de la periferia pulmonar, y sendos focos de condensación comprometiendo los segmentos basales de ambos lóbulos inferiores y el segmento posterior del lóbulo superior derecho. Se superpone un patrón reticular fino, intralobulillar. Derrame pleural bilateral de leve a moderado, no observo realce de las hojas pleurales ni signos de loculación. Aorta y arteria pulmonar de calibre normal, placas ateromatosas mixtas en el arco aórtico, aorta descendente y troncos supraaórticos, que no estenosan el lumen. Corazón levemente aumentado de tamaño en forma global. Derrame pericárdico laminar. Hay una vía venosa por vía yugular interna derecha con extremo distal a nivel de la cava superior.
Impresión: Los hallazgos descritos a nivel del parénquima pulmonar son compatibles con neumonía por germen oportunista. No se demostró neumomediastino. Derrame pleural bilateral.